Tomografía computada de tórax
Hallazgos: Aorta de calibre normal, permeable. Ateromatosis cálcica aórtica y de vasos supra aórticos. Raíz aórtica de morfología tricúspide, con velos finos no calcificados. Diámetros de la raíz aórtica: Anillo: 25 mm. Senos: 33 mm. Unión seno tubular: 26 mm. No presenta alteraciones parietales, salvo moderada calcificación yuxtaductal. Aumento de calibre del tronco de la arteria pulmonar hasta 45 mm. Se observa comunicación de morfología tubular (Krichenko C) entre el istmo de la aorta y el tronco de la arteria pulmonar, de aproximadamente 7 mm de longitud por 4 mm de diámetro, permeable, correspondiente a ductus arterioso persistente. Cardiomegalia global. Superficies pleurales y pericardio sin alteraciones. Vía aérea central permeable. Opaciades pleuro-pulmonares apicales de aspecto residual. Nódulo de 3 mm en el segmento basal posterior del lóbulo inferior izquierdo (imagen 167), de 5 mm en el segmento basal lateral del lóbulo inferior izquierdo (imagen 114). de 5 mm en el segmento posterior del lóbulo superior derecho (imagen 50) y de 5 mm en el segmento superior del lóbulo inferior derecho (imagen 78), estos dos últimos adosados a pleura. No se observan imágenes de condensación. Atelectasia subsegmentaria basal izquierda. No se observa linfonodos mediastínicos aumentados de tamaño. Tiroides de tamaño normal. Nódulo hipodenso de 7 mm en el lóbulo izquierdo. Dos nódulos calcificados de 4 y 6 mm en la mama izquierda.
Impresión diagnóstica: Hallazgos compatibles con ductus arterioso persistente. Cardiomegalia. Signos de hipertensión pulmonar. Nódulos pulmonares bilaterales, inespecíficos. Nódulo tiroídeo derecho y nódulos mamarios izquierdos calcificados. Se sugiere estudio dirigido.